Tomografía computada de tórax
Antecedentes: Neoplasia de colon.
Descripción de hallazgos: Tráquea y bronquios permeables. Parénquima: Nódulo de 5 mm en el lóbulo inferior derecho de contorno bien delimitado (imagen 149). Enfisema pulmonar centrolobulillar moderado. Pleura: Normal. Aorta torácica de trayecto y calibre normal. Placas de ateroma en la pared aórtica y pequeña placa cálcica en la arteria DA. Arteria pulmonar de calibre normal. Corazón: Nódulo de 20 mm, ovalado y bien delimitado, adherido a la pared anterosuperior y con gruesas calcificaciones en la periferia. Su estructura levemente heterogénea con una densidad de hasta 41 UH. Cámaras cardíacas de tamaño normal. Linfonodos mediastínicos: Normales. Esófago: Sin hallazgos. Estructura ósea: Fractura costal derecha consolidada. Pared torácica: Sin hallazgos. Tiroides: Nódulos bilaterales de hasta 10 mm.
Impresión: Nódulo pulmonar derecho naturaleza indeterminada. Nódulo sólido de la aurícula derecha de aspecto no agresivo, posiblemente un mixoma. Enfisema pulmonar. Aterosclerosis aórtica y coronaria.